HALLAZGOS: Adecuado contraste de arteria pulmonar y ramas principales. No se observa defectos de llene sugerentes de trombos. Tronco de la arteria pulmonar de calibre normal. Cámaras cardíacas de tamaño conservado, con una relación VD-VI menor de uno. Aorta torácica de calibre normal. No se observa linfonodos mediastínicos aumentados de tamaño. No se observa derrame pleural. Vía aérea central permeable. Engrosamiento de las paredes bronquiales en lóbulos inferiores, especialmente a izquierda, con algunos fenómenos de impactación mucosa de la vía aérea periférica. Focos de relleno alveolar bilaterales de distribución en parche y predominio peribroncovascular, asociado a algunas densidades mal definidas centrolobulillares, especialmente en el lóbulo inferior izquierdo, algunas con distribución de “árbol en brote”. No se observa neumotórax. Esqueleto torácico sin lesiones destructivas.
IMPRESIÓN DIAGNÓSTICA: Compromiso alveolar multifocal según lo descrito asociado a signos inflamatorios bronquiales, posiblemente en contexto inflamatorio-infeccioso. Sin evidencias de tromboembolismo pulmonar.